Tomografía computada de tórax
Hallazgos: Vía aérea principal permeable. Resolución de las opacidades centrolobulillares en vidrio esmerilado en el segmento posterior del lóbulo superior derecho y del segmento superior del lóbulo inferior derecho, persistiendo solo un pequeño foco en vidrio esmerilado residual en el segmento posterior de lóbulo superior derecho. El foco de condensación peribroncovascular alargado y periférico del segmento apicoposterior del lóbulo superior izquierdo, no muestra cambios. No se han agregado lesiones nodulares de aspecto sospechoso. Densidades en banda de aspecto atelectásico en el lóbulo inferior izquierdo y língula, sin variación significativa. Derrame laminar izquierdo, de menor cuantía. No se observa derrame a derecha. Pericardio sin alteraciones. Grandes vasos mediastínicos permeables y de calibre conservado. Placas calcificadas parietales aórticas y placa hipodensa en el origen de la arteria subclavia izquierda. Corazón de tamaño normal. Extensas calcificaciones en arterias coronarias. No se observan linfonodos mediastínicos aumentados de tamaño. No se identifican lesiones óseas infiltrativas evidentes en estudio torácico. Cambios degenerativos multisegmentarios en columna vertebral.
Impresión: Estudio sin evidencia de diseminación al tórax de primario conocido. Resolución de las opacidades centrolobulillares en vidrio esmerilado del pulmón derecho. Pequeño foco de condensación del lóbulo superior izquierdo, sin cambios respecto a estudio previo. Derrame pleural laminar izquierdo. Ateromatosis aortocoronaria.